Tomografía computada de tórax

Hallazgos:
Tráquea y bronquios principales permeables. No se observan focos de condensación pulmonar, derrame pleural ni neumotórax. Nódulo calcificado de 5 mm en el segmento basal posterior del lóbulo inferior derecho. Nódulo de 2 mm en el segmento apico posterior del lóbulo superior izquierdo. Corazón de tamaño normal. Grandes vasos mediastínicos de configuración y calibre normal. No se observan adenopatías mediastínicas. Pequeños engrosamientos pleurales en la pared posterior del hemitorax derecho, de espesor no mayor a 4 mm, una de ellas asociada a una calcificación lineal.

Impresión diagnóstica:
Nódulo calcificado del lóbulo inferior derecho, de aspecto benigno. Pequeño nódulo del lóbulo superior izquierdo, de aspecto indeterminado. Placas de engrosamiento pleural a derecha, de aspecto inespecifico.